Informe de TC de tórax

Hallazgos:
Árbol traqueo-bronquial principal permeable. Pulmones sin imágenes de condensación ni nódulos mayores de 4 mm, con algunas bandas atelectásicas subsegmentarias en LM y LSD. Superficies pleurales y pericardio sin alteraciones. Corazón de tamaño normal. Placas ateromatosas calcificadas en arteria coronaria izquierda. Grandes vasos mediastínicos de trayecto y calibre normales. El tronco de la arteria pulmonar mide 20mm de diámetro. No se observan linfonodos mediastínicos mayores de 10mm, hay algunos periesofágicos de hasta 7 mm. Esqueleto torácico sin lesiones de aspecto agresivo.

Impresión diagnóstica:
Ateromatosis coronaria.